TC de tórax

Hallazgos:
Examen técnicamente adecuado, con buena opacificación de la arteria pulmonar y sus ramas. No se observan defectos de llene en el árbol arterial pulmonar compatibles con trombos. Tronco de la arteria pulmonar de 33 mm de diámetro. Cámaras cardiacas de tamaño conservado, con relación VD/VI < 1. Ateromatosis aórtica y de vasos supraaórticos. Múltiples adenopatías y pequeños linfonodos mediastínicos calcificados. El de mayor tamaño de 14 mm paratraqueal derecho. No se observa derrame pleural. Árbol traqueo-bronquial principal permeable. Foco de condensación del lóbulo superior derecho con lesiones cavitadas la mayor de ellas central de aproximadamente 26 mm de diámetro, con nivel hidroaéreo. Opacidades en vidrio esmerilado parcheadas de predominio periférico y basal., donde se asocian a algunas bronquiectasias y bronquiolectasias. Cambios degenerativos de la columna dorsal.

Impresión:
Examen sin evidencias de tromboembolismo pulmonar. Neumonía del lóbulo superior derecho, con lesiones cavitadas según lo descrito. Opacidades en vidrio esmerilado bibasales asociadas algunas bronquiectasias y bronquiolectasias por tracción que pueden estar en contexto de enfermedad pulmonar difusa o corresponder a etiología inflamatoria - Infeccioso. Linfonodos mediastínicos calcificados probablemente secuelares. Dilatación del tronco de la arteria pulmonar. Ateromatosis aórtica y de vasos supraaórticos. Se sugiere control.